Hallazgos:
Adecuado contraste de arteria pulmonar y ramas principales. Defectos de llene en las ramas arteriales para el segmento anterior del lóbulo superior derecho, rama para el lóbulo medio y para el segmento basal posterior del lóbulo inferior derecho, compatibles con trombos. Arteria pulmonar de calibre normal a nivel del tronco, mide 25 mm. Cámaras cardíacas de tamaño conservado, con una relación ventrículo derecho/ventrículo izquierdo menor a 1. Aorta y troncos supraaórticos sin alteraciones. No se observa linfonodos mediastínicos aumentados de tamaño. Vía aérea central permeable. Pulmones adecuadamente insuflados, sin imágenes de condensación. No se observa derrame pleural ni neumotórax. Aumento de tamaño de la glándula tiroides, principalmente a expensas del lóbulo derecho, el que presenta dos nódulos, uno sólido de 9 mm y otro calcificado de 4 mm.

Impresión diagnóstica:
Tromboembolismo pulmonar derecho según lo descrito sin signos de sobrecarga ventricular derecha. Bocio nodular.